Descripción de hallazgos:
Examen técnicamente adecuado, con buena opacificación de la arteria pulmonar y sus ramas. No se observan defectos de llene en el árbol arterial pulmonar compatibles con trombos agudos. Trombo lineal de aspecto crónico en el segmento basal medial del LID. Tronco de la arteria pulmonar de 23 mm de diámetro. Relación VD/VI < 1. Ambos valores en rango normal. Grandes vasos mediastínicos sin alteraciones. Linfonodos mediastínicos paratraqueales, paracardiacos, de cadena mamaria izquierda e hiliares aumentados de tamaño. Corazón de tamaño normal. Superficies pleurales y pericardio sin alteraciones. Árbol traqueo-bronquial principal permeable. Engrosamiento bronquial bilateral. Imágenes lineales dadas por fenómeno de hipoinsuflación en las regiones posteriores de ambos lóbulos inferiores. Sin imágenes de condensación. Engrosamiento septal basal bilateral que puede estar en el contexto de edema. Esqueleto torácico sin lesiones.

Impresión:
Examen sin evidencias de tromboembolismo pulmonar agudo. Pequeño trombo lineal de aspecto crónico en el LID. Engrosamiento intersticial bilateral que puede estar en el contexto de congestión vascular o eventualmente una infiltración leucémica. Linfonodos mediastínicos e hiliares aumentados de tamaño